Tomografía computada de tórax

Descripción de hallazgos:
Arbol traqueobronquial principal permeable. Vasos mediastínicos de calibre y trayecto conservado. Pulmones adecuadamente insuflados. No se observan signos de neumotórax ni derrame pleural. No se observan signos de condensación. Corazón de tamaño normal. No se observan linfonodos mediastínicos aumentados de tamaño.

Impresión:
Examen sin hallazgos patológicos.